Descripción de hallazgos:
Examen técnicamente adecuado, con buena opacificación de la arteria pulmonar y sus ramas. Pequeño defecto de llene central en una rama de la arteria pulmonar para el segmento basal lateral del lóbulo inferior izquierdo, que determina dilatación vascular. En relación a este segmento, se identifica una condensación de morfología triangular y que presenta significativo menor realce con el uso de contraste. No identifico otros defectos de llene sugerentes de trombos. Diminución de las atelectasias lingulares. Los restantes opacidades de aspecto atelectásico bilaterales permanecen sin variación significativa, con adecuado realce parenquimatoso. Corazón de tamaño normal, con relación VD / VI menor de 1. Grandes vasos mediastínicos de calibre normal. Tronco de la arteria pulmonar mide 26 mm. Pericardio sin derrame. Leve derrame pleural bilateral, mayor a derecha. Vía aérea central permeable, con tubo traqueal a 30 mm de la carina. No se identifican linfonodos mediastínicos aumentados de tamaño. Esqueleto torácico sin lesión de aspecto destructivo evidentes. Sonda enteral cursando por esófago, con extremo distal avanzado al estómago. Vía venosa central derecha en con extremo distal insinuado en aurícula derecha.

Impresión:
Tromboembolismo pulmonar de una rama segmentaria en lóbulo inferior izquierdo, de aspecto reciente, sin signos de sobrecarga ventricular derecha. Asocia imagen de condensación que impresiona corresponder a un pequeño infarto pulmonar. Se ha agregado leve derrame pleural bilateral. Persisten similares las restantes atelectasia bilaterales.